TC de tórax

Hallazgos:
Numerosos nódulos pulmonares bilaterales, de distintos tamaño, de distribución con patrón peri linfático, presentes en ambos campos pulmonares, correspondiendo a lo de mayor tamaño a dos nódulos en el segmento apical y ápico posterior respectivamente de aproximadamente 15 mm cada uno. Tráqueo y bronquios principales permeables. Engrosamiento difuso de las paredes bronquiales. Foco irregular de relleno alveolar comprometiendo segmentos basales del lóbulo inferior derecho, con pequeña area de cavitacion. No observo áreas de panalización, enfisema ni otros signos de fibrosis pulmonar. Leve derrame pleural derecho laminar, con realce significativo de las hojas pleurales. A nivel del mediastino se advierte linfonodos calcificados de ubicación para traqueal superior derecha. Esófago torácico sin evidente engrosamiento, mostrando una imagen sugerente de un divertículo en su tercio medio aspecto lateral derecho. Aorta y arteria pulmonar de calibre normal. Corazón de tamaño normal, no observo alteraciones peri cárdicas. Incidentalmente se observa un nódulo con densidad adiposa, de 10 mm en la glándula supra renal derecha.

Impresión diagnóstica:
Compromiso pulmonar difuso, de patrón micronodular peri linfático, considerar en diagnóstico diferencial neumoconiosis y sarcoidosis. El foco de relleno alveolar descrito en el lóbulo inferior derecho impresiona de origen infeccioso, entre las etiologías considerar TBC dada la presencia de cavitación. Derrame pleural derecho leve, con realce pleural. Nódulo supra renal derecho compatible con mielolipoma.